Informe de TC de tórax

Hallazgos:
Árbol traqueobronquial principal permeable. Pequeños divertículos traqueobronquiales. Bronquiectasias y bronquielectasias por tracción. Áreas de retículo y panal subpleural, mayor hacia las bases. Extensas opacidades en vidrio esmerilado bilaterales, con distribución en mosaico, asociado a áreas de hiperlucencia en el lóbulo medio y língula, sugerentes de trastorno de la perfusión. No se identifican focos de condensación ni nódulos sospechosos. Leve derrame pleural izquierdo. No se observa neumotórax. Corazón de tamaño normal. No se observa derrame pericárdico. Grandes vasos mediastínicos de calibre normal. El tronco de la arteria pulmonar mide 25 mm. Ateromatosis cálcica del arco aórtico, vasos supraaórticos y aorta descendente. Adenopatías paratraqueales inferiores y subcarinales de hasta 13 mm. No se observan lesiones óseas de aspecto agresivo. Hernia hiatal.

Impresión:
Opacidades en vidrio esmerilado difusas con patrón indeterminado para covid19. Similares hallazgos pueden ser observados en otras infecciones (pneumocistis por ej), exacerbación de una EPD y hemorragia alveolar. Enfermedad pulmonar intersticial difusa fibrótica compatible con UIP. Leve derrame pleural izquierdo. Adenopatías paratraqueales y subcarinales. Ateromatosis aórtica y de vasos supraaórticos.